Tomografía computada de tórax

Hallazgos:
Árbol traqueo bronquial principal permeable. Pequeños nódulos pulmonares bilaterales (10 aproximadamente) , algunos paracisurales con aspecto de linfonodos intrapulmonares .El mayor mide aproximadamente 3 mm y se ubica en el segmento basal posterior del LID. Superficies pleurales y pericárdicas sin alteraciones. No hay derrame pleural. Corazón de tamaño normal. Grandes vasos mediastínicos de trayecto y calibre conservado. Linfonodo subcarinal aumentado de tamaño de 15 mm y paratraqueal inferior derecho de 11 mm. Hernia hiatal. Esqueleto óseo sin lesiones líticas. Ascitis perihepática y peri esplénica. Superficie peritoneal nodular. Hígado de forma conservada, bordes lisos, sin lesiones focales.

Impresión:
Pequeños nódulos pulmonares de naturaleza indeterminada. Adenopatías mediastínicas. Engrosamiento nodular de la superficie peritoneal, compatible con localizaciones secundarias. Ascitis.